TC de tórax
Hallazgos: Examen técnicamente adecuado, con buena opacificación de la arteria pulmonar y sus ramas. No se observan defectos de llene en el árbol arterial pulmonar compatibles con trombos. Tronco de la arteria pulmonar de 29 mm de diámetro. Cámaras cardiacas de tamaño conservado, con relación VD/VI < 1. Ateromatosis calcificada de aorta, troncos supraaorticos y arterias coronarias. Restantes vasos del mediastino sin alteraciones. Linfonodos mediastínicos aumentados en número, de hasta 8 mm de eje menor a nivel paratraqueal izquierdo. Superficies pleurales y pericardio sin alteraciones. Tubo traqueal a 30 mm de la carina. Árbol traqueo-bronquial principal permeable, con secreciones en tráquea. Enfermedad pulmonar difusa, con gradiente apicobasal, caracterizada por retículo intralobulillar, bronquiolectasias por tracción y panalización, de predominio subpleural y hacia las bases. Imágenes de relleno alveolar en ambas bases, de predominio posterior. Neumomediastino. Esqueleto torácico sin lesiones traumáticas ni infiltrativas evidentes.
Impresión diagnóstica: Examen sin evidencias de tromboembolismo pulmonar. Enfermedad pulmonar difusa, con patrón UIP. Condensaciones bibasales, que pueden estar en contexto inflamatorio-infeccioso. Neumomediastino. Ateromatosis aorto-coronaria.